TC de tórax

Descripción de hallazgos:
Artefacto movimiento respiratorio, que limita calidad del examen. Tráquea y bronquios principales permeables. No han aparecido imágenes de condensación. Han progresado los fenómenos atelectásicos del campo pulmonar derecho, actualmente existe atelectasia lobar inferior derecha. Aumento del derrame pleural derecho, el cual se observa de moderada a severa cuantía. Similar derrame pleural laminar izquierdo. El tronco de la arteria pulmonar mide 28 mm. Existen las múltiples adenopatías cervicales inferiores y axilares bilaterales, paratraqueales superiores e inferiores, subcarinales, hiliares bilaterales, paracardíacas y retrocrurales. Disminución del tamaño de algunas adenopatías, particularmente las cervicales y axilares, estas últimas de hasta 21 mm (antes 24 mm). Las adenopatías mediastínicas e hiliares no muestran cambios significativos. Corazón de tamaño normal. Persisten los signos de edema de las partes blandas de la pared toracoabdominal a nivel dorsolumbar.

Impresión diagnóstica:
Atelectasia lobar inferior derecha. Aumento de derrame pleural derecho, actualmente de moderada-severa cuantía. Derrame pleural laminar izquierdo. Compromiso adenopático cervical inferior, mediastínico, axilar en contexto de síndrome linfoproliferativo, con algunos linfonodos axilares y cervicales de menor tamaño. Resto del estudio no muestra cambios significativos.